Hallazgos: Traquea y bronquios principales permeables. Dilatación bronquial en bronquio para el segmento posterior del lóbulo superior derecho. Bandas lineales bilaterales que pueden corresponder a atelectasias subsegmentarias o lesiones residuales. Captación mucosa de la vía aérea distal en el lóbulo medio. No se observan nódulos pulmonares. No se observa derrame pleural. Grandes vasos de configuración normal. Ateromatosis aórtica. Leve dilatación de aorta ascendente con un diámetro máximo de 4 cm. Corazón de tamaño normal. No se observan linfonodos mediastínicos hiliares mayores de 1 cm. Hernia hiatal. La estructura ósea destaca importante osteopenia.
Impresión: Bronquiectasias en el segmento posterior del lóbulo superior derecho e impactación mucosa en el lóbulo medio. Ateromatosis aórtica. Hernia hiatal.